TC de tórax
Hallazgos: Árbol traqueo-bronquial principal permeable. Impactación mucosa en la vía aérea distal de lóbulos superiores. Pulmones sin imágenes de condensación. Nódulo sólidos subpleural en el segmento lateral del LM de 4 mm (imagen 180). No se observa derrame pleural ni neumotórax. Corazón de tamaño normal. No se identifica derrame pericárdico. Grandes vasos mediastínicos de trayecto y calibre normales. No se observa linfonodos mediastínicos aumentados de tamaño. Esqueleto torácico sin lesiones óseas traumáticas ni infiltrativas evidentes. Tiroides aumentada de tamaño con múltiples pequeños nódulos hipodensos y uno de mayor tamaño que ocupa el lóbulo derecho e istmo, de 13 mm. Pequeña hernia de Bochdalek derecha conteniendo tejido adiposo. Catéter con reservorio pectoral derecho con extremo distal en aurícula derecha.
Impresión: Pequeño nódulo pulmonar del lóbulo medio, de naturaleza indeterminada. Bocio nodular.